Hallazgos:
Artefacto de movimiento e hipoinsuflación. Tráquea y bronquios principales permeables. No se identifican imágenes de condensación ni nódulos pulmonares mayores de 5 mm. Algunas opacidades basales en el aspecto posterior de ambos campos pulmonares, posiblemente por hipoventilación. Placas ateromatosas calcificadas en el aspecto anterior de la aorta ascendente y en menor cuantía en región sinusal. También se identifican algunas placas cálcicas en el cayado y aorta descendente. Vasos supraaórticos de calibre y trayecto conservado, con placas cálcicas en origen de arterias subclavias. Tronco de la arteria pulmonar de calibre normal. Corazón de tamaño normal. Calcificaciones en vasos coronarios. Pericardio sin alteraciones. Distancia mínima borde posterior del esternón pericardio- VD de 16 mm. No se observa derrame pleural. No se identifican linfonodos mediastínicos aumentados de tamaño. Esqueleto torácico sin lesiones traumáticas ni destructivas evidentes. Cambios degenerativos en columna dorsal. Leve dilatación esofágica.

Impresión:
Ateromatosis aortocoronaria y de vasos supraaórticos. Leve dilatación esofágica.